HALLAZGOS:
Conglomerado de adenopatías yugular inferior izquierdo que se continua hacia la region supraortica, donde engloba los vasos sin estenosarlos. Otro conglomerado en la region subcarinal, y otro periartico bajo que a traves del hiato se continua con masa retroperitoneal, este ultimo determina lesiones líticas por contiguidad en los cuerpos vertebrales de T11 y T12. Arbol traqueo-bronquial principal permeable. Pulmones adecuadamente insuflados. No se observan imágenes de condensación ni nódulos. Derrame pleural izquierdo leve. Pericardio sin alteraciones. Corazón de tamaño normal. Grandes vasos mediastínicos de calibre conservado. Como variante anatómica se identifica vena cava superior izquierda persistente con tronco venoso, la que drena en el seno coronario.

IMPRESIÓN:
Multiples conglomerados de adenopatías cervicotoracica y mediastínicas asociada a lesiones líticas de los cuerpos vertebrales de T11 y T112 de aspecto neoplásico. Derrame pleural izquierdo.